Informe de TC de tórax

Hallazgos:
Examen técnicamente adecuado, con buena opacificación de la arteria pulmonar y sus ramas. No se observan defectos de llene en el árbol arterial pulmonar compatibles con trombos. Tronco de la arteria pulmonar de 27 mm de diámetro. Cámaras cardiacas de tamaño conservado, con relación VD/VI < 1. Ateromatosis cálcica coronaria. Grandes vasos mediastínicos de calibre y trayecto conservados. Ateromatosis cálcica aórtica y de vasos supraaórticos. Linfonodos hiliares derechos aumentados de tamaño hasta 11 mm y adenopatía subcarinal con una pequeña calcificación de 12 mm. Algunos linfonodos calcificados en mediastino paraaórticos, hiliares bilaterales y subcarinales. No se observa derrame pleural. Pericardio sin alteraciones. Árbol traqueo-bronquial principal permeable. Diminución del volumen lingular, con atelectasia cicatricial asociada a la presencia de bronquiectasias de aspecto varicoso. Pulmones sin imágenes de condensación ni nódulos mayores de 5 mm. No se identifican lesiones infiltrativas ni destructivas evidentes en el esqueleto torácico. Cambios degenerativos en la columna dorsal. Fracturas antiguas consolidadas del cuarto y quinto arco costal anterior izquierdo. Pequeña hernia hiatal por deslizamiento. Glándula tiroides aumentada de tamaño, con extensión intratorácica a expensas del lóbulo tiroideo derecho. Pequeña calcificación en la glándula mamaria derecha. En cortes visibles del abdomen se identifica engrosamiento nodular de la glándula suprarrenal izquierda, no caracterizable en este estudio no dirigido.

Impresión diagnóstica:
Examen sin evidencias de tromboembolismo pulmonar. Adenopatías mediastínicas e hiliares derechas. Ateromatosis aortocoronaria vasos supraaórticos. Bocio intratorácico. Hernia hiatal Nódulo suprarrenal izquierdo.